TOMOGRAFÍA COMPUTADA DE TÓRAX

DESCRIPCIÓN DE HALLAZGOS:
Se compararon los nódulos pulmonares de mayor tamaño ubicados en los siguientes segmentos: Actual (mm) Junio (mm) Medial del lóbulo medio: 9,3 8,6 Lateral del lóbulo inferior derecho: 13,4 13,1 Superior del lóbulo inferior derecho: 6.2 6,4 Posterior del lóbulo inferior izquierdo: 8,9 9,2 El resto de los nódulos visibles aún están presentes. No han aparecido otros nódulos. No se observan focos de consolidación pulmonar. Enfisema pulmonar paraseptal y centrolobulillar. Adenopatías mediastínicas sin cambios de tamaño, la mayor de ellas se ubica en la ventana aortopulmonar, mide 29 mm. Grandes vasos y corazón de tamaño normal. Calcificaciones parietales aórticas. Lesión costal derecha presente, sin variación

IMPRESIÓN:
Examen sin variaciones al comparar con estudio anterior.